TC de tórax
Hallazgos: Tráquea y bronquios fuentes permeables. Importante disminución de calibre del bronquio lobar inferior izquierdo por compresión de adenopatía hiliar de 22 mm de diámetro. Extenso derrame pleural izquierdo con engrosamientos pleurales nodulares que realzan con contraste. Masa sólida heterogénea paracardíaca izquierda de 45 mm. compatible con adenopatías confluentes Masa sólida heterogénea en mediastino anterior de 41 mm. compatible con adenopatías confluentes Adenopatías hiliares izquierdas, la mayor de 21 mm. Adenopatías paravertebrales izquierdas, de aproximadamente 20 mm de diámetro. Masas retroperitoneales pre y paraaórticas compatibles con conglomerado de adenopatías. Engloban ramas arteriales viscerales, sin ocluirlas. La mayor mide aproximadamente 66 mm a nivel de la emergencia de los vasos renales. Masa sólida esplénica de aproximadamente 11 cm de diámetro, con invasión de la cúpula frénica y cavidad pleural. Contacta con la base pulmonar izquierda, no pudiendo descartar invasión del parénquima pulmonar. Nódulo de la pared torácica de 25 mm de diámetro, en 10° espacio subcostal izquierdo. Grandes vasos mediastínicos de trayecto y calibre normal. Calcificaciones parietales aórticas. Dudosa imagen de defecto de llene en rama arterial pulmonar subsegmentaria del lóbulo inferior izquierdo. Bronquiectasias quísticas y varicosas en el lóbulo inferior derecho y segmento posterior del lóbulo superior derecho. Corazón de tamaño normal. Adenopatías axilares.
Impresión: Masas de adenopatías confluentes en los sitios descritos, asociado a masa esplénica, derrame pleural izquierdo y nódulos pleurales, posiblemente en el contexto de desorden linfoproliferativo. Dudosa imagen de tromboembolismo subsegmentario en rana arterial del lóbulo inferior izquierdo,